Informe de TC de tórax

Hallazgos:
Adecuada opacificación del tronco de la arteria pulmonar, que se de calibre normal. Defecto de llenado de ramas subsegmentarias basales lateral y posterior izquierdas, y basal lateral derecha. Corazón de tamaño normal. Relación VD/VI menor a 1. Grandes vasos mediastínicos sin alteraciones. No se observa derrame pericardico. Traquea y bronquios principales permeables. Adenopatias hiliares bilaterales Pulmones hipoinsuflados, con leves fenómenos hipoventilatorios en ambas bases. No hay condensaciones. No hay signos de enfermedad de vía aérea pequeña. No se observa derrame pleural. Incidentalmente se observa una imagen quística renal derecha de 9,9 cm de diámetro mayor, asociada a adelgazamiento del parénquima, que impresiona corresponder a hidronefrosis.

Impresión:
Tromboembolñismo pulmonar subsegmentario bibasal. Hidronefrosis severa derecha. Se sugiere evaluar dirigidamente.